Informe de TC de tórax

Hallazgos:
Árbol traqueo-bronquial principal permeable, con algunas secreciones en el lumen de la tráquea. No se observan imágenes de condensación. Tenues densidades nodulares centrolobulillares en lóbulos superiores compatible con bronquiolitis respiratoria. Leve enfisema paraseptal, de predominio en los lóbulos superiores Atelectasias subsegmentarias basales posteriores Pequeño nódulo solido, en el segmento apical del LSD (imagen 47), mide 3 mm. Nódulo de 5 mm, subpleural en lóbulo inferior derecho (imagen 68). Corazón de tamaño normal, no se observa alteración del pericardio. Grandes vasos mediastínicos de trayecto y calibre normales. Linfonodos paratraqueales visibles, de menos de 10 mm. Adenopatía hiliar derecha de 10 mm. Esqueleto torácico sin lesiones traumáticas ni infiltrativas evidentes. En las imágenes del abdomen superior, se observa vesícula biliar con contenido hipodenso, en la zona de declive que pudiera corresponder a barro biliar o cálculos.

Impresión:
Signos de bronquiolitis respiratoria asociada a leve enfisema. Adenopatía hiliar derecha. Nódulos pulmonares de naturaleza indeterminada Barro o bien litiasis de la vesícula biliar.